Tomografía computada de tórax
Antecedentes: Caída. Anemia progresiva.
Hallazgos: Vía aérea permeable. Arteria pulmonar levemente aumentada de calibre, mide 31 mm. Sin defectos de llene en la circulación pulmonar. Aorta de trayecto y calibre normal. Troncos supraaórticos permeables. Corazón aumentado de tamaño a expensas principalmente de la aurícula izquierda. Prótesis valvular mitral. Vía aérea permeable. No se observan focos de condensación o nódulos mayores de 5 mm. Fina cicatriz parenquimatosa en el lóbulo superior derecho. Opacidades hipoventilatorias posteriores derechas. No se observa derrame pleural o neumotórax. Linfonodos hiliares y mediastínicas de tamaño normal. Suturas metálicas esternales. Estructura ósea sin lesiones destructivas o traumáticas. Gran colección hemática en las partes blandas dorsal-lateral derecha, de 10,8 x 9,6 por 5,6 en los diámetros anteroposterior, cefalocaudal y transversal respectivamente contactando la escápula, adyacente al músculo infraespinoso, asociado a edema circundante. No observo extravasación de medio de contraste en la fase angiográfica o tardía.
Impresión diagnóstica: Gran hematoma de la región dorsolateral derecha adyacente a la escápula. Prótesis valvular mitral.